DESCRIPCIÓN DE HALLAZGOS:
Arbol tráqueo bronquial principal permeable. Nodulo solido de 6 mm en el lóbulo inferior izquierdo, sin alteraciones. Superficies pleurales de pericardio sin alteraciones. Corazón de tamaño normal. Grandes vasos mediastínicos de trayecto y calibre conservado. El tronco de la arteria pulmonar mide 24 mm. La raíz de la aorta ascendente mide 33 mm. No se observan linfonodos aumentados de tamaño conservados. No se observan lesiones óseas destructivas.

IMPRESIÓN DIAGNÓSTICA:
Examen sin evidencias de diseminación secundaria. Pequeño nodulo pulmonar de naturaleza indeterminada, estable en tamaño